TOMOGRAFÍA COMPUTADA DE TÓRAX
HALLAZGOS: Vía aérea principal permeable. No se observa imágenes de condensación. Opacidad pulmonar focal en el segmento basal lateral del lóbulo inferior derecho y atelectasias subsegmentarias en lóbulo medio y lóbulos inferiores. Imagen quística de 12 mm subpleural en el segmento medial del lóbulo medio. No se observa derrame pleural. Grandes vasos mediastínios de calibre conservado. Corazón de tamaño normal. Linfonodos mediastínicos de tamaño normal. Resección de parte del séptico arco costal y signos de fracturas antiguas en el quinto, sexto y octavo arcos costales a derecha.
IMPRESIÓN DIAGNÓSTICA: Atelectasias subsegmentarias de lóbulo medio y lóbulos inferiores. Cambios post quirúrgicos y fracturas antiguas de la parrilla costal derecha.